Hallazgos: Examen técnicamente adecuado, con el buena opacificación de arteria pulmonar y sus ramas. Artefacto de movimiento respiratorio. Defecto de llene en arterias segmentaria basal alteral para el lóbulo inferior derecho compatible con trombosis. Tronco arteria pulmonar mide 28 mm de diámetro. Cámaras cardíacas aumentada de tamaño de forma global, sin signos actuales de sobrecarga. No se observan linfonodos mediastínicos aumentados de tamaño. Leve derrame pleural bilateral. Tráquea y bronquios principales permeables. No se observan imágenes de condensación. Leve enfisema pulmonar Tubo endotraqueal a 12 mm de la carina.
Impresión: Pequeño defecto de llene sugerente de TEP de arterias segmentaria para lóbulo inferior derecho, sin signos de sobrecarga. Cardiomegalia global Leve derrame pleural bilateral algo mayor a derecha.